DESCRIPCIÓN DE HALLAZGOS:
Árbol tráqueo-bronquial principal permeable. Grandes vasos mediastínicos de trayecto y calibre normales, con algunas placas de ateroma calcificadas parietales. Pulmones bien insuflados, sin imágenes de condensación. Nódulo de 4 mm en el segmento anterior del lóbulo superior derecho y de 2 mm en el segmento medial del lóbulo medio, sin variaciones respecto a TC previa. No se observa derrame pleural. Linfonodos mediastínicos sin cambios de tamaño. Corazón de tamaño normal. Reservorio de quimioterapia con catéter subclavio izquierdo, con extremo distal insinuado en vena cava superior.

IMPRESIÓN DIAGNÓSTICA:
Nódulos pulmonares de naturaleza indeterminada, sin cambios. Ateromatosis cálcica aórtica.